Tomografía computada de tórax
Hallazgos: Árbol tráqueo-bronquial principal permeable. No se observan imágenes de condensación. Mínima disminución de tamaño de los nódulos en los segmentos apical y posterior del lóbulo superior derecho y en el segmento inferior de la língula, actualmente miden 3, 5 y 3 mm respectivamante (imagen 38, 105 y 174, antes 4, 6 y 4 mm respectivamente). No se observan nuevos nódulos sospechosos. Granulomas pulmonares calcificados bilaterales, sin cambios. Superficies pleurales y pericardio sin alteraciones. No se observa derrame pleural. Grandes vasos mediastínicos de trayecto y calibre normal. Ateromatosis cálcica aortocoronaria y los vasos supraaórticos. Persiste pequeño trombo residual lineal en la rama para el lóbulo inferior izquierdo. Corazón de tamaño normal. Adenopatía supraclavicular izquierda de 10 mm y linfonodo paraaórtico derecho de 4 mm, ambos de menor tamaño que en estudio previo. No se observan lesiones destructiva del esqueleto torácico. Cambios degenerativos de la columna dorsal. Reservorio de quimioterapia en la región pectoral derecha, con el extremo distal del catéter en la vena cava superior.
Impresión diagnóstica: Disminución de tamaño de los nódulos pulmonares conocidos. Ateromatosis cálcica aortocoronaria y los vasos supraaórticos. Resto sin cambios.